Informe de TC de tórax

Hallazgos:
Árbol tráqueo bronquial principal permeable y de calibre normal. Volúmenes pulmonares conservados, no se observa imágenes de condensación. Han aparecido numerosos nódulos pulmonares bilaterales, los mayores de ellos miden 18 y 9 mm y se ubican en situación yuxta diafragmática en segmento basal anterior del lóbulo inferior derecho y en el segmento superior del mismo lóbulo, respectivamente. No se observa derrame pleural ni neumotórax. Se observa disminución de calibre del tronco venoso braquio cefálico y la vena subclavia asociado a importante circulación venosa colateral, con prominencia del sistema ácigos. Resto de los grandes vasos del mediastino de trayecto y calibre normal. Linfonodos mediastínicos normales. Corazón de tamaño normal, sin derrame pericárdico.

Impresión:
Metástasis pulmonares. Secuelas de trombosis crónica de la vena innominada y subclavia izquierda